Descripción de hallazgos: Aorta torácica de calibre y trayecto conservados en todos sus segmentos. Medidas de la aorta: Segmento Medida (mm) Anillo valvular aórtico 24 Porción sinusal 35 Unión sino-tubular 28 Aorta ascendente proximal 32 Aorta ascendente distal 33 Arco aórtico transverso 30 Arco aórtico distal 32 Istmo 30 Aorta descendente 26 Aorta infradiafragmática 24 Aorta a la altura del tronco celíaco 24 Aorta a la altura de la arteria mesentérica superior 20 Aorta a la altura de las arterias renales 19 Como variante anatómica destaca origen aberrante de la arteria subclavia derecha con trayecto retro-esofágico. Ateromatosis cálcica aortica marginal. No se observan dilataciones aneurismáticas ni imagen de desgarro mediointimal. Tronco de la arteria pulmonar de calibre normal (29 mm). Corazón de tamaño normal. Ateromatosis cálcica de arterias coronarias. No se observa derrame pleural. Pericardio sin alteraciones. No se observan linfonodos mediastínicos aumentados de tamaño. Árbol traqueo-bronquial principal permeable. No se observan focos de condensación. Imágenes lineales reticulares en el segmento anterior del LSD con aspecto de cambios fibrocicatriciales. Esqueleto torácico sin lesiones óseas traumáticas ni destructivas evidentes. Hernias diafragmáticas postero-laterales bilaterales de contenido adiposo. Nódulo tiroideo de 16 mm en el itsmo. Lesión hepática hipovascular ubicada en el segmento IVa de 6 mm.
Impresión diagnóstica: Estudio sin evidencias de disección aórtica. Ateromatosis aorto-coronaria. Nódulo tiroideo. Lesión hipovascular hepática de naturaleza indeterminada.